TC de tórax
Hallazgos: Examen limitado por artefacto de movimiento respiratorio y adquisición en fase espirativa. Árbol traqueo-bronquial principal permeable. Nódulo de 3 mm en el segmento ápico-posterior del LSI y nódulo de 2 mm calcificado en el segmento posterior del LSD, benigno. Mínimo enfisema paraseptal y centrolobulillar. Opacidades reticulares subpleurales bilaterales de predominio basal, con escasas bronquiolectasias por tracción, sin panalización. Foco de condensación periférico triangular, de base pleural, de densidad heterogénea y áreas líquidas en su interior, ubicado en el segmento basal anteromedial del lóbulo inferior izquierdo. Derrame pleural bilateral, laminar a derecha y leve a izquierda. Pericardio sin alteraciones. Corazón de tamaño normal. Grandes vasos mediastínicos de trayecto y calibre normales. Placas de ateromas calcificadas en las arterias coronarias, el origen de los vasos supra-aórticos y aorta. Leve dilatación y contenido hipodenso central en rama de la arteria pulmonar para el segmento basal posterior del lóbulo inferior derecho, en este estudio no angiográfico. No se observa linfonodos mediastínicos aumentados de tamaño. Esqueleto torácico sin lesiones infiltrativas evidentes. Nódulo hipodenso en el lóbulo tiroideo derecho, de 26 mm de diámetro mayor.
Impresión: Foco de condensación periférico del lóbulo inferior izquierdo, que, por sus características, puede corresponder a neumonía abscedada o a un infarto pulmonar. Posible tromboembolismo pulmonar segmentario basal derecho, sin signos de sobrecarga ventricular derecha. Signos de enfermedad pulmonar difusa con algunos elementos de fibrosis. Pequeño nódulo pulmonar en el lóbulo superior izquierdo, de carácter inespecífico. Derrame pleural laminar a derecha y leve a izquierda. Leve enfisema pulmonar. Ateromatosis aorto-coronaria. Nódulo tiroideo derecho.